Informe de TC de tórax

Hallazgos:
Adecuado contraste de la arteria pulmonar y sus ramas principales. No se observa defectos de llene sugerentes de trombos. Tronco pulmonar de calibre normal. Corazón de tamaño normal. No se observa derrame pericárdico. Aorta torácica de calibre normal. No se identifica adenopatías mediastínicas. No se observa derrame pleural. Vía aérea principal permeable. No se identifica focos de condensación ni nódulos sospechosos. Esqueleto torácico sin lesiones infiltrativas.

Impresión:
Sin evidencias de tromboembolismo pulmonar.